Hallazgos: Persiste compromiso difuso del parénquima pulmonar, caracterizado por nódulos distribuidos al azar, de distintos tamaños y que van desde 1 a 10 mm de diámetro. Persiste el engrosamiento septal de los lóbulos superiores. La masa de aspecto neoplásico del lóbulo inferior izquierdo paramediastínico, presenta similares tamaños en el plano transaxial (10 cm) y en el plano céfalo-caudal (5,8 cm). El loculo de derrame pleural de la base izquierda en relacion a la pleurodesis ha aumentado de tamaño respecto al examen previo. En el ápice del lóbulo del pulmón izquierdo ha aparecido un loculo de 8 cm en el plano transaxial y 4,8 cm en el plano céfalo-caudal, con una densidad promedio de 25 UH. Aorta y arteria pulmonar de calibre normal, permeables. Corazón de tamaño normal. No hay derrame pericárdico. Reservorio de quimioterapia in situ, sin variaciones ni signos de complicación. No observo lesiones oseas sospechosas de diseminación.
Impresión: Control Ca. Pulmonar etapa IV, con multiples localizaciones secundarias, sin cambios de tamaño respecto a examen previo. Loculos de derrame pleural secundarios a pleurodesis.